INFORME DE TC DE TÓRAX
HALLAZGOS: Examen técnicamente adecuado, con buena opacificación de la arteria pulmonar y sus ramas. Defecto de llene central de rama para el segmento basal posterior del lóbulo inferior derecho, compatible con tromboembolismo. Tronco de la arteria pulmonar de 25 mm de diámetro. Cámaras cardiacas de tamaño conservado, con relación VD/VI < 1. En la región apical del ventriculo derecho se observa defecto redondeado entre las trabéculas que puede corresponder a trombo, sin cambios respecto a estudio previo. Calcificaciones coronarias. Cambios propios de cirugía de revascularización miocárdica. Grandes vasos mediastínicos sin alteraciones. Ateromatosis calcificada aórtica. Múltiples adenopatías cervicales inferiores bilaterales, prevasculares, periaórticas, subcarinales, hiliares bilaterales, cardiofrénicas y retrocrurales similares a estudio previo. Ha aparecido leve neumotórax derecho. Leve derrame pleural bilateral, mayor a derecha de leve menor cuantía, asociado a engrosamiento nodular de la pleural e invasión de la pared torácica, con compromiso de costilla adyacente. Tubo de drenaje pleural con extremo distal en tercio medio del hemitorax derecho insinuado en el espacio pleural, en relación al derrame. Árbol traqueo-bronquial principal permeable. Múltiples nódulos y masas pulmonares de distribución aleatoria, sin variación respecto a estudio previo. Atelectasias basales bilaterales. Importante enfisema de partes blandas de la pared torácica derecha y de la región cervical inferior.
IMPRESIÓN DIAGNÓSTICA: Leve neumotórax derecho no visible en estudio previo. Leve derrame pleural bilateral, mayor a derecha de leve menor cuantía. Tromboembolismo pulmonar segmentario derecho e imagen de trombo en VD, sin cambios respecto estudio previo. Importante enfisema de partes blandas de la pared torácica derecha y de la región cervical inferior. Resto del examen sin variación respecto a estudio previo.